HALLAZGOS:
Árbol traqueo-bronquial principal permeable. Discreta disminución de la masa mediastínica y conglomerado de adenopatías mediastínicas, hiliares y supraclaviculares descritas en estudios previos, no significativo. Leve disminución del engrosamiento intersticial axial y periférico. Nódulos bilaterales de similar cantidad, sin cambios significativos. Han disminuido significativamente foco de condensación del lóbulo medio y una opacidad nodular de alveolar de la língula. Corazón de tamaño normal. Grandes vasos mediastínicos de trayecto y calibre normales. Reaparición de derrame pleural bilateral leve a izquierda y moderado a derecha. Retiro de pigtail derecho. Atelectasia pasiva leve basal derecha. Persiste foco de condensación en lóbulo superior derecho, sin cambios significativos. Esqueleto torácico sin lesiones traumáticas ni infiltrativas evidentes.

IMPRESIÓN:
Derrame pleural bilateral, mayor a derecha. Disminución de foco de condensación del lóbulo medio, de opacidades lingulares y de engrosamiento del intersticio axial. Resto del examen sin cambios significativos.